Informe de TC de tórax
Hallazgos: Árbol traqueobronquial principal permeable. Secreciones a nivel de la tráquea. No se observa imágenes de condensación. Nódulo sólido de 6 mm en segmento posterior del lóbulo superior derecho (imagen 131). Otro nódulo sólido de 6 mm en segmento superior del lóbulo inferior derecho (imagen 146). Densidad lineal en el segmento apicoposterior del lóbulo superior izquierdo, asociado a leve dilatación bronquial focal e impactación mucosa, de aspecto residual. Leve enfisema centrolobulillar y paraseptal de predominio los lóbulos superiores. Fino retículo subpleural pulmonar bilateral de predominio basal. Superficies pleurales y pericardio sin alteraciones. Corazón de tamaño normal. Calcificaciones coronarias. Grandes vasos mediastínicos de trayecto y calibre normales. Enfermedad ateromatosa de la aorta descendente con placas calcificadas y no calcificadas. No se observa adenopatías mediastínicas. Esqueleto torácico sin lesiones traumáticas ni destructivas.
Impresión: Nódulos pulmonares derechos de naturaleza indeterminada. Leve enfisema pulmonar. Enfermedad intersticial pulmonar leve. Ateromatosis aórtica y coronaria.